TC de tórax
Hallazgos: Tráquea y bronquios principales permeables, de calibre normal. Pulmones adecuadamente insuflados. Tenues focos en vidrio esmerilado de morfología redondeada y de predominio periférico en ambos lóbulos superiores y lóbulo inferior derecho. Mínimo derrame pleural izquierdo asociado a atelectasia pasiva subsegmentaria basal posterior. Adenopatía subcarinal de hasta 10 mm. Corazón de tamaño normal. Sin derrame pericárdico. Placas calcificadas en vasos coronarios. Grandes vasos mediastínicos de trayecto y calibre normal. Ateromatosis parcialmente calcificada en aorta y borrar vasos supraaórticos. Cambios degenerativos de columna vertebral. Fractura con aplastamiento de cuerpos vertebrales T4 y T7.
Impresión: Hallazgos descritos son altamente sugerente de neumonía por covid. Mínimo derrame pleural izquierdo. Adenopatía mesentérica. Ateromatosis aortocoronaria de vasos supraaórticos. Fracturas en campos vertebrales T4 y T7.